HALLAZGOS: Árbol traqueo-bronquial principal permeable. Pulmones adecuadamente insuflados, sin imágenes de condensación ni nódulos. Superficies pleurales y pericardio sin alteraciones. Corazón de tamaño normal. Grandes vasos mediastínicos de trayecto y calibre normales. El tronco de la arteria pulmonar mide 25 mm. No se observan linfonodos mediastínicos aumentados de tamaño. En ventana ósea no se identifican lesiones.
IMPRESIÓN DIAGNÓSTICA: Examen sin hallazgos patológicos.